Informe de TC de tórax

Descripción de hallazgos:
Vía aérea principal permeable. No se observan focos de condensación. Pequeños focos de engrosamiento pleural apical bilaterales. Dos nódulos de 2 mm en el LSD (imágenes 35 y 42). Dos nódulos de 3 mm en los segmentos lateral del LM (imagen 67) y basal anterior del LID (imagen 94). Nódulo alargado de 4 mm en el segmento medial del LM (imagen 64). Pequeñas opacidades nodulares subpleurales bilaterales menores de 4 mm. No se observa derrame pleural. Grandes vasos mediastínicos de calibre conservado. Corazón de tamaño normal. Linfonodos mediastínicos de tamaño normal. Tenues imágenes hipodensas bien delimitadas, de aspecto lítico en el esternón y en cuerpos vertebrales dorsales.

Impresión:
Pequeños nódulos pulmonares derechos de naturaleza indeterminada. Tenues imágenes osteolíticas en cuerpos vertebrales y esternón, inespecíficas, que pudieran ser de origen secundario.